Hallazgos: Árbol tráqueo-bronquial principal permeable. Grandes vasos mediastínicos de trayecto y calibre normal. Aorta y coronarias con calcificaciones parietales marginales. Pulmones bien insuflados, sin imágenes de condensación. Nódulo de 12 mm de bordes irregularres en segmento apical de LSD (medía 14 mm). Engrosamiento pleural nodular difuso a derecha con algunas imágenes radiodensas (antecedente de pleurodesis). No se observa derrame pleural. No se observa linfonodos mediastínicos aumentados de tamaño. Corazón de tamaño normal. Tiroides aumentada de tamaño, con nódulos bilaterales, el mayor a izquierda de 16 mm.
Impresión: Engrosamiento pleural nodular compatible con cambios post pleurodesis. Nódulo pulmonar de naturaleza indetermina con leve disminución de su tamaño respecto a examen previo de 12/08/2011. Bocio multinodular. Se sugiere ecografía de tiroides para mejor caracterización.